Descripción de hallazgos: Artefacto de movimiento respiratorio y cardíaco, que degrada la calidad del estudio. No se observa defectos de llene en el árbol arterial pulmonar compatibles con trombos de aspecto agudo ni crónico. Tronco de la arteria pulmonar de 41 mm. Cavidades cardíacas aumentadas de tamaño, con relación VD / VI menor a 1. Placas ateromatosas de la aorta y troncos supraaórticos. Catéter yugular derecho con su extremo distal en aurícula derecha, catéter yugular izquierdo con su extremo distal en vena cava superior. Vía aérea principal permeable. Tubo traqueal a 30 mm de la carina. Persisten los focos de condensación y atelectasia del lóbulo inferior derecho y de gran parte del lóbulo inferior izquierdo, junto con los otros pequeños focos de relleno alveolar peribroncovasculares y periféricos en el segmento apical del lóbulo superior derecho y lateral del lóbulo medio. Persiste también el patrón de atenuación en mosaico pulmonar bilateral, con áreas hipodensas con menor número estructuras vasculares, posiblemente en contexto de hipertensión pulmonar. Derrame pleural laminar izquierdo y leve a derecha. Linfonodo retrocrural izquierdo sin cambios. Esqueleto torácico sin lesiones óseas traumáticas ni destructivas.
Impresión: Examen sin evidencias de tromboembolismo pulmonar. Resto sin cambios significativos respecto a examen previo.